HALLAZGOS: Arbol tráqueo bronquial principal permeable. Pulmones bien insuflados sin imágenes de condensación. En comparación con examen previo el nódulo ubicado en segmento ápico posterior del lóbulo superior ya no es visible como tal, solo se ve representado por una tenue área de opacidad en vidrio esmerilado. Nódulos subpleurales de aproximadamente 3 mm. en segmento posterior de lóbulo superior derecho y de 3 mm. en segmento lateral del lóbulo medio, estables . No se observa derrame pleural. No se observa linfonodos mediastínicos aumentados de tamaño. Grandes vasos mediastínicos de trayecto y calibre normal. La aorta ascendente mide 23 mm. y la descendente 19 mm. El tronco de la arteria pulmonar mide 23 mm. Corazón de tamaño normal. Pericardio sin alteraciones.
IMPRESIÓN: Resolución casi completa de nódulo del LSI. Estabilidad de diminutos nódulos subpleurales bilaterales.